DESCRIPCIÓN DE HALLAZGOS: Examen técnicamente adecuado, con buena opacificación de la arteria pulmonar y sus ramas. No se observa defectos de llene en el árbol arterial pulmonar compatibles con trombos. Tronco de la arteria pulmonar mide 25 mm. Cámaras cardíacas de tamaño conservado, con relación VD /VI menor a 1.Superficie pericárdica sin alteraciones. Restantes vasos mediastínicos sin alteraciones, como variante anatómica se observa el nacimiento de la arteria vertebral izquierda del arco aórtico. Derrame pleural bilateral leve, sin cambios significativos. Ascenso del hemidiafragma derecho. Tráquea y bronquios fuentes permeables. Atelectasia de lóbulo medio y lóbulo inferior derecho y atelectasia parcial del lóbulo inferior izquierdo. El bronquio intermedio se encuentra permeable. No se observa linfonodos mediastínicos aumentados de tamaño. Esqueleto torácico sin lesiones traumáticas ni infiltrativas evidentes.
IMPRESIÓN: Examen sin evidencias de tromboembolismo pulmonar. Atelectasia de lóbulos medio e inferior derecho. Atelectasia parcial del lóbulo inferior izquierdo. Derrame pleural bilateral leve de similar cuantía. Resto del examen sin cambios significativos.